INFORME DE TC DE TÓRAX
DESCRIPCIÓN DE HALLAZGOS: Vía aérea principal permeable, con algunas pequeñas imágenes nodulares parietales en la traquea, posiblemente calcificadas. No se observan focos de condensación. En particular, no se observan nódulos pulmonares. No se observa derrame pleural. Linfonodos mediastínicos de tamaño normal, algunas espontáneamente calcificados. Grandes vasos mediastínicos de calibre normal, con algunas placas de ateroma parcialmente calcificadas aórticas y en arteria subclavia izquierda. Corazón de tamaño normal. Calcificaciones en arterias coronarias.
IMPRESIÓN: Sin evidencias de neumoconiosis. Ateromatosis cálcica aórtica, de arterias coronarias y subclavia izquierda.